Hallazgos: Examen con artefacto de movimiento hacia las bases, lo que degrada la calidad de la imagen. Árbol traqueobronquial principal permeable. Nódulo de 4 mm en el segmento anterior del LSI sin cambios (imagen 44). Imagen nodular adosada a vaso en el segmento ápico posterior del LSI (imagen 46), de menor tamaño, actualmente de 3 mm. Nódulo de 4 mm en el segmento medial del LM sin cambios respecto a estudio previo (imagen 83).No han aparecido nuevos nódulos. No se observan imágenes de condensación. Retículo y engrosamiento de septos y escaso vidrio esmerilado en el aspecto posterior de ambos lóbulos inferiores, de mayor cuantía a derecha, no presente en examen previo. Superficies pleurales y pericardio sin alteraciones. Corazón de tamaño normal. Grandes vasos mediastínicos de calibre y trayecto normales, permeables. Ateromatosis cálcica aórtica y de vasos supra aórticos. Linfonodos paratraqueales inferiores derechos aumentados de tamaño hasta 11 mm, sin cambios. Linfonodo periesofágico de 5 mm, sin cambios. Engrosamiento de la pared del esófago distal y unión gastroesofágica. Esqueleto torácico sin lesiones.
Impresión diagnóstica: Nódulos pulmonares estables. Linfonodos mediastínicos aumentados de tamaño, sin cambios. Retículo, septos y escaso vidrio esmerilado en el aspecto posterior de ambas bases, que puede estar en el contexto de una manifestación inicial de toxicidad a quimioterapia. Ateromatosis cálcica aórtica y de vasos supra-aórticos. Engrosamiento parietal del esófago distal y antro gástrico, sin cambios.